Informe de TC de tórax
Hallazgos: El tronco de la arteria pulmonar se ve dilatado, mide 33 mm. Se demuestra adecuada permeabilidad hasta el nivel subsegmentario de las ramas intrapulmonares. No se observa dilatación de arterias bronquiales ni atenuación pulmonar en mosaico. Parénquima pulmonar bien insuflado, con un área de fibrosis cortical anterior que compromete el lóbulo superior derecho y lóbulo medio de aspecto post radioterapia, a este nivel también se observa una línea de sutura tipo stappler. Nódulos pulmonares descritos en estudios previos entre ellos tomografía computada de Abril 2013 no presentan variaciones significativas. Aorta torácica de calibre normal con calcificación del arco aórtico. Corazón de tamaño normal, no observo dilatación del ventrículo derecho. El retorno venoso pulmonar es normal. Resto del estudio sin variación respecto a estudio previo disponible.
Impresión: Estudio sin evidencias de tromboembolismo pulmonar agudo ni crónico Signos de hipertensión pulmonar.